Tomografía computada de tórax
Hallazgos: Arbol tráqueo bronquial principal permeable. No hay focos de condensación. Nódulo sólido en segmento posterior del lóbulo superior derecho de 6 mm. y de 3 mm en el segmento superior del LID. Nódulo de 4 mm en el segmento basal anteromedial izquierdo y otro de 3 mm. Granuloma calcificado izquierdo. Banda atelectásica en lóbulo inferior izquierdo en segmento basal lateral. No se observa derrame pleural. Silueta cardiaca de tamaño normal. Grandes vasos mediastínicos de calibre y trayecto conservados. Aorta ascendente mide 37 mm., la aorta ascendente 26 mm. y el tronco de la arteria pulmonar 25 mm. Linfonodos mediastínicos menores de 10 mm. Esqueleto óseo sin lesiones. Se observa una imagen nodular hipodensa con una pared bien delimitada ubicada en tejido adiposo dorsal.
Impresión: Pequeños nódulos pulmonares de naturaleza indeterminada. Nódulo cutaneo dorsal derecho.